INFORME DE TC DE TÓRAX
DESCRIPCIÓN DE HALLAZGOS: Árbol tráqueo-bronquial principal permeable. Tubo T a 4 cm de la carina. Opacidad pulmonares difusas (condensación y vidrio esmerilado) mayor a derecha, que ha aumentado respecto a examen previo, lo que puede ser secundario solo a menor insuflación. Se asocia a bronquiolectasias por tracción lo que sugiere etapa fibroproliferativa de SDRA. Extenso derrame pleural, bilateral mayor a derecha. Impresiona de similar cuantía que en examen previo. Persiste neumotórax izquierdo, de menor cuantía que en examen previo. Tubo pleural ingresando por hemitórax izquierdo. Grandes vasos mediastínicos de trayecto y calibre normal. Arteria pulmonar dilatada con 33 mm (antes 28 mm). Vía venosa ingresando por vena yugular derecha, cuyo extremo distal se ubica en vena cava superior. Linfonodos mediastínicos de hasta 12 mm de diámetro mayor. Corazón de tamaño normal. Esófago con sonda enteral avanzada hacia abdomen.
IMPRESIÓN: Control de distress respiratorio, sin cambios significativos Neumotórax izquierdo de leve menor cuantía que en examen previo. Signos de hipertensión pulmonar.